DESCRIPCIÓN DE HALLAZGOS: Aparición de defecto de llene compatible con trombo agudo en la arteria interlobar derecha, con extensión a la arteria lobar inferior y segmentaria basal medial. Grandes vasos mediastínicos de calibre normal. Tronco de la arteria pulmonar de 26 mm de diámetro, sin cambios. Corazón de tamaño normal, con relación con relación VD/VI < 1. Adenopatía paratraqueal inferior derecha de 14 mm y linfonodo subcarinal con calcificación. No se observa derrame pleural ni pericárdico. Vía aérea principal permeable. Compromiso pulmonar bilateral de todos los lóbulos, de similar extensión, pero con progresión de la mayoría de las extensas opacidades en vidrio esmerilado a condensaciones, persistiendo el predominio periférico y basal. Enfisema centroacinar y paraseptal bilateral de predominio derecho, sin variaciones. No se aprecian lesiones óseas traumáticas ni de características agresivas.
IMPRESIÓN DIAGNÓSTICA: Defecto de llene en la aorta torácica descendente, compatible con pequeño trombo flotante, sin estenosis significativa. Tromboembolismo pulmonar agudo derecho, con compromiso de las arterias interlobar, lobar inferior y segmentaria basal medial, sin signos de sobrecarga ventricular. Compromiso pulmonar bilateral, de similar extensión y mayor densidad. Resto del estudio sin cambios significativos.